TC de tórax
Hallazgos: Vía aérea central permeable. No se observan focos de condensación. No han aparecido nuevos nódulos pulmonares. Pequeños nódulos pulmonares sólidos de hasta 2mm en el segmento basal posterior del lóbulo inferior izquierdo (imagen 222) y en el segmento basal lateral del lóbulo inferior derecho (imagen 243), sin cambios significativos de tamaño. Superficies pleurales y pericardio sin alteraciones. Grandes vasos mediastínicos de calibre y trayecto normales. Corazón de tamaño normal. No se observan adenopatías mediastínicas, hiliares ni axilares. No se identifican lesiones óseas traumáticas ni destructivas evidentes en el esqueleto torácico.
Impresión: Estudio sin evidencia de recidiva intratorácica del primario conocido. Pequeños nódulos pulmonares sin cambios.